TC de tórax

Descripción de hallazgos:
Examen técnicamente adecuado, con buena opacificación de la arteria pulmonar y sus ramas. No se observa defectos de llene en el árbol arterial pulmonar compatibles con trombos. Tronco de la arteria pulmonar mide 23 mm. Cámaras cardíacas de tamaño conservado, con relación VD/VI menor a 1. Restantes vasos mediastínicos de trayecto y calibre normales. Placas calcificadas en aorta y vasos supraaórticos. Ateromatosis calcificada de arterias coronarias. No se observa linfonodos mediastínicos aumentados de tamaño. Superficies pleurales y pericardio sin alteraciones. Árbol traqueo-bronquial principal permeable. No se observa imágenes de condensación ni nódulos sospechosos. Atelectasia basal izquierda. Moderado enfisema centrolobulillar y paraseptal en lóbulos superiores. Fracturas costales derechas, signos de consolidación en evolución.

Impresión diagnóstica:
Examen sin evidencias de tromboembolismo pulmonar. Enfisema pulmonar. Ateromatosis cálcica aortocoronaria y de vasos supraaórticos. Fracturas costales derechas.